Descripción de hallazgos:
Árbol tráqueo-bronquial principal permeable. Grandes vasos mediastínicos de trayecto normal. No se observa imágenes de trombo en el lecho arterial pulmonar. Bandas de condensación en ambos lóbulos inferiores. Conglomerado de adenopatías a nivel subcarinal de 5.7 cm en el eje craneo.caudal, 4 cm de diámetro transverso y 2 cm en el eje anteroposterior , con calcificaciónes nodulares en su interior. Derrame pleural residual a derecha, con burbujas de gas en su espesor. Corazón de tamaño normal.

Impresión diagnóstica:
Sin signos de tromboembolismo pulmonar actual. Adenopatías mediastínicas calcificadas. Derrame pleural derecho residual.